INFORME DE TC DE TÓRAX
HALLAZGOS: Arbol tráqueo bronquial principal permeable. Parénquima pulmonar sin imágenes de condensación. Grandes vasos mediastínicos de calibre y trayecto normal. No se observan linfonodos de tamaño aumentado. Corazón de tamaño normal. Superficies cardíacas y pericárdicas sin alteraciones. No se observa derrame pleural. Esqueleto torácico sin lesiones. Opacidad nodular subpleural 5 mm. en lóbulo inferior izquierdo de aspecto benigno.
IMPRESIÓN: Examen sin hallazgos significativos.